Tomografía computada de tórax

Hallazgos:
Árbol tráqueo-bronquial principal permeable. Grandes vasos mediastínicos de trayecto y calibre normal. Pulmones bien insuflados, con múltiples nódulos pulmonares bilaterales en similar cantidad respecto a examen previo. El nódulo de segmento superior del LII mide 8 mm. El nódulo del segmento lateral del LII mide 7 mm. El nódulo del segmento posterior del LID mide 10 mm. Leve aumento de la densidad del parénquima en vidrio esmerilado, sin variación. No se observa derrame pleural. No se observa linfonodos mediastínicos aumentados de tamaño. Corazón de tamaño normal. En el cuerpo vertebral T4 se observa un área lítica inespecífica que no presenta cambios respecto a examen anterior.

Impresión:
Control Ca pulmonar con mínimo aumento de tamaño de un nódulo pulmonar respecto a control previo, mientras el resto permanece estable.